Informe de TC de tórax
Descripción de hallazgos: Desviación de la tráquea a derecha por secuelas atelectásicas retráctiles apicales, sin cambios. Bronquios principales permeables. Bronquiectasias de predominio apicales y lingular, asociado a atelectasia cicatricial completa del lóbulo superior derecho y lóbulo medio, y parcial del lóbulo superior izquierdo, similar a estudio previo. Areas de aumento de la densidad parchado en vidrio esmerilado con patrón en mosaico de perfusion Nódulos centrolobulillares mal definidas algunos con distribución en árbol en brote. De distribución difusos y de predominio de los lóbulos inferiores, similares al estudio previo Superficies pleurales sin alteraciones, no se observa derrame pleural. Corazón de tamaño normal. Ha aparecido leve derrame pericárdico. Leve aumento de calibre del tronco de la arteria pulmonar, mide 30 mm, sin cambios. Ateromatosis de la aorta, arteria subclavia izquierda y tronco arterial braquiocefálico. Adenopatías calcificadas subcarinales y paratraqueales izquierdas, sin cambios. Hernia hiatal, con ascenso del fondo gástrico al tórax, sin cambios. Espondilosis dorsal.
Impresión: Hallazgos considerados atípicos para Neumonía COVID-19. Extensas atelectasias cicatriciales de lóbulos superiores y lóbulo medio, sin cambios significativos. Signos de enfermedad de la vía aérea pequeña, se sugiere descartar infección por mycobacterio atípico Leve dilatación del tronco de la arteria pulmonar, sin cambios. Hernia hiatal por deslizamiento, sin cambios. Ateromatosis aórtica. Espondilosis dorsal.